Tomografía computada de tórax

Descripción de hallazgos:
Tráquea y bronquios permeables, de calibre conservado. Parénquima pulmonar de estructura normal, sin focos de condensación ni nódulos. Banda de aspecto atelectásico basal izquierdo. No se observan defectos de llene en el territorio vascular pulmonar en este control. Grandes vasos de calibre conservado. Corazón de tamaño normal. Linfonodos mediastínicos sin alteración.